Descripción de hallazgos:
Examen técnicamente limitado (paciente no responde ordenes). El árbol traqueo bronquial principal se observa permeable. No se observa focos de condensación. Algunas bandas atelectásicas finas en las bases pulmonares. Aorta alongada con calcificaciones parietales. Cámaras cardíacas aumentadas de tamaño. Calcificaciones parietales aórticas y en arterias coronarias. Linfonodos subcarinales discretamente aumentados de tamaño. Dilatación del tronco de la arteria pulmonar.